Hallazgos: Árbol tráqueo-bronquial principal permeable. Discretas atelectasias. No se identifica imágenes de condensación. Moderado engrosamiento pleural subdiafragmático de hasta 9 mm y nódulo basal derecho de 12 mm que estaba presente en estudio anterior según historia clínica. Corazón de tamaño normal. Tronco de la arteria pulmonar de calibre normal, mide 26 mm de diámetro. No se identifica linfonodos mediastínicos aumentados de tamaño. No se identifica lesiones traumáticas ni destructivas del esqueleto óseo torácico. Signos de espondilosis dorsal multisegmentaria. Pequeña hernia hiatal.
Impresión: Engrosamiento pleural basal derecho y nódulo adyacente que no presentaría cambios.